INFORME DE TC DE TÓRAX

ANTECEDENTES:
Obs neumonía aspirativa.

DESCRIPCIÓN DE HALLAZGOS:
Tráquea y bronquios permeables. Engrosamiento bronquial bilateral de predominio en los lóbulos inferiores. Dilatación bronquial cilíndrica basal bilateral. En ambos lóbulos inferiores y el lóbulo medio se observan nódulos centrolobulillares, algunos con morfología de árbol en brote. También se observan algunos pequeños nódulos apicales derechos y un foco de condensación en el segmento apical, adyacente a la superficie mediastínica. Cambios cicatriciales en el lóbulo superior izquierdo, hacia medial, contactando mediastino y con dilatación bronquial asociada. Algunas imágenes de impactación mucosa de la vía aérea. No se observa derrame pleural. Aorta torácica de calibre conservado. Placas de calcio la pared aórtica y arterias coronarias. Aumento calibre del tronco de la arteria pulmonar, mide 31 mm. Corazón de tamaño normal. Linfonodos mediastínicos levemente aumentados de tamaño, de hasta 11 mm. Estructura ósea sin lesiones destructivas. Cambios degenerativos de columna.

IMPRESIÓN DIAGNÓSTICA:
Signos inflamatorios bronquiales bilaterales y bronquiectasias basales. Pequeño foco de condensación en el lóbulo superior derecho y signos de bronquiolitis infecciosa bilateral. Aterosclerosis aórtica y coronaria.